Tomografía computada de tórax

Descripción de hallazgos:
Artefactos de movimiento e hipoinsuflación que limitan parcialmente la evaluación. Árbol tráqueo-bronquial principal permeable. No identifico focos categóricos de condensación. Bandas atelectásicas bilaterales, mayores hacia las bases. Bronquiectasias e imágenes de aspecto residual hacia el ápice derecho y en menor medida en el lóbulo superior izquierdo. Bronquiectasias cilíndricas en el segmento superior del lóbulo inferior derecho. Enfisema paraseptal de predominio medial y posterior y bulas de hasta 26 mm en el lóbulo inferior derecho. No se observa derrame pleural. Calcificaciones pleurales en relación al segmento superior del lóbulo inferior izquierdo. Grandes vasos mediastínicos de calibre normal. Como variante anatómica se observa origen común del tronco arterial braquiocefálico derecho y de la carótida común izquierda. Calcificaciones parietales en arco y aorta descendente. Troncos supraaórticos elongados, con calcificaciones en sus orígenes. Corazón de tamaño normal. Finas calcificaciones en vasos coronarios. Pericardio fino, sin derrame. Linfonodo subcarinal calcificado. Adenopatía hiliar derecha y subcarinal de hasta 11 mm. Restantes linfonodos del mediastino menores de 10 mm. Espondilosis dorsal multisegmentaria, con fracturas y aplastamiento de cuerpos vertebrales T11 y L1. Secuelas de fracturas consolidadas en arcos costales derechos. Aumento de tamaño de la glándula tiroidea, con nódulos hipodensos, el mayor izquierdo 10 mm y con algunas calcificaciones.

Impresión:
Bronquiectasias y bandas parenquimatosas de aspecto cicatricial en ambos lóbulos superiores. Bronquiectasias cilindricas en el segmento superior del lóbulo inferior derecho. Enfisema pulmonar y bulas en pulmón derecho. Ateromatosis aórtica, coronaria y de vasos supraaórticos. Bocio nodular. Espondilosis dorsal multisegmentaria, con fracturas y aplastamiento de cuerpos vertebrales.